TC DE TÓRAX

DESCRIPCIÓN DE HALLAZGOS:
Hipoinsuflación pulmonar. Vía aérea central permeable. Condensación del lóbulo inferior izquierdo y patrón micronodular difuso bilateral, sin cambios significativos. Leve disminución de cuantía del derrame pleural loculado derecho. Ha aumentado levemente el moderado derrame pleural izquierdo, también loculado, con áreas espontáneamente hiperdensas de aspecto hemático en sus porciones declives. Ya no se identifica el neumotórax apical izquierdo. Dos tubos de drenaje izquierdos, sin cambios de posición. Hematoma de las partes blandas de la pared costal izquierda sin variación significativa. Derrame pericárdico laminar, de menor cuantía. Fracturas recientes de los arcos costales posteriores de la sexta y séptima costillas izquierdas. Sonda enteral por esófago torácico con extremo a nivel gástrico. Vía venosa por acceso periférico en extremidad superior derecha con extremo distal insinuado en aurícula derecha. Resto del estudio sin variaciones significativas.

IMPRESIÓN:
Leve aumento del derrame pleural loculado izquierdo, con contenido de aspecto hemático en su espesor. Disminución del derrame pleural loculado derecho. Derrame pericárdico laminar de menor cuantía. Resto del estudio sin variaciones significativas.